Tomografía computada de tórax

Hallazgos:
Examen técnicamente adecuado, con buena opacificación de la arteria pulmonar y sus ramas. No se observa defectos de llene en el árbol arterial pulmonar compatibles con trombos. Tronco de la arteria pulmonar de 31 mm de diámetro. Cámaras cardiacas con leve dilatación de la aurícula izquierda, relación VD/VI < 1. Pequeña calcificación del anillo mitral. Restantes vasos mediastínicos de calibre y trayecto normales, con placas de ateromas parcialmente calcificadas aórticas y en el origen de los vasos supraaórticos, algunas de superficie irregular en el arco aórtico y aorta descendente. No se observa linfonodos mediastínicos aumentados de tamaño. Linfonodos calcificados paratraqueales derechos, subcarinales e hiliares a derecha. Derrame pleural laminar bilateral. Árbol traqueo-bronquial principal permeable. Mínimo retículo subpleural y bronquiolectasias por tracción aisladas, sin cambios. No se observa imágenes de condensación ni nódulos pulmonares de carácter sospechoso. Atelectasias subsegmentarias en ambos lóbulos inferiores, língula y lóbulo medio. Leve engrosamiento septal liso de predominio basal derecho. Esqueleto torácico sin lesiones infiltrativas evidentes. Secuelas de fracturas costales anteriores bilaterales. Pequeños nódulos hipodensos en el lóbulo tiroideo derecho.

Impresión:
Examen sin evidencias de tromboembolismo pulmonar. Algunos signos de edema pulmonar. Leve dilatación del tronco de la arteria pulmonar. Ateromatosis aórtica.